TC de tórax
Hallazgos: Adecuada opacificación de arterias pulmonares. No se identifican defectos intraluminales sugerentes de tromboembolismo pulmonar. Árbol tráqueo-bronquial principal permeable. Pulmones bien insuflados, sin sombras de condensación. Tenue engrosamiento intersticial intralobulillar periférico, de predominio izquierdo, inespecífico, y algunas imágenes sugerentes de árbol en brote. No se observa derrame pleural. No se observa linfonodos mediastínicos aumentados de tamaño. Grandes vasos mediastínicos de trayecto y calibre normal. Tronco de arteria pulmonar dentro de limites normales. se observan algunas placas de ateroma calcificadas en aorta. Corazón de tamaño normal, con adecuada relación entre sus cámaras. Calcificaciones en arterias coronarias
Impresión: Examen sin hallazgos sugerentes de TEP Ateromatosis cálcica coronaria y aórtica. Tenue compromiso intersticial inespecífico, asociado a tenue compromiso de vía aérea pequeña.